Informe de TC de tórax
Hallazgos: Árbol tráqueo-bronquial principal permeable. Grandes vasos mediastínicos de trayecto y calibre normal. Nodulo de 7 mm de diámetro en el segmento superior del lobulo inferior derecho, de forma poligonal y adosado a la superficie pleural cisural. Nodulo de 3 mm en el segmento apico posterior del lobulo superior izquierdo. No se observa derrame pleural. No se observa linfonodos mediastínicos aumentados de tamaño. Corazón de tamaño normal.
Impresión: Nodulo poligonal y subpleural del lóbulo inferior derecho. Por su forma y ubicación posiblemente corresponde a un linfonodo intrapulmonar. Pequeño nódulo pulmonar de naturaleza indeterminada en el lobulo superior izquierdo.